Informe de TC de tórax
Descripción de hallazgos: A estos nódulos visibles se han agregado focos de ocupación del espacio aéreo de contornos parcialmente definidos y de morfología nodular, algunos de los cuales se rodean de un halo en vidrio esmerilado y que muestran broncograma aéreo. Los signos de enfermedad intersticial permanecen sin variación al igual que los granulomas calcificados visibles. Ateromatosis aórtica y de arterias coronarias. Corazón de tamaño normal. Linfonodos mediastínicos sin variaciones. No se observan lesiones óseas.
Impresión: Nódulos pulmonares estables al comparar con estudio previo. Aparición de focos de condensación en ambos pulmones que plantean el diagnóstico de una enfermedad infecciosa. Se sugiere controlar. Enfermedad pulmonar intersticial sin variaciones significativas. Ateromatosis aórticas y de arterias coronarias.